Hallazgos: Árbol traqueo-bronquial principal permeable. Tubo traqueal a 75 mm de la carina, en posición alta. Secreciones en bronquios para el segmento posterior del LSD, y los bronquios para ambos lóbulos inferiores. Focos de condensación y atelectasia en ambas bases pulmonares, asociados a nódulos centrolobulillares en ambos lóbulos inferiores y segmento posterior del LSD. Enfisema intersticial. Extenso neumotórax y neumomediastino que sea extiende a abdomen y partes blandas cervicotorácicas constituyendo extenso enfisema subcutáneo. Corazón de tamaño normal. Grandes vasos mediastínicos de trayecto y calibre normales. Catéter yugular derecho, con extremo distal en vena cava superior, sin trombos en su trayecto. No se observan linfonodos mediastínicos aumentados de tamaño. Fractura del cuerpo del esternón, no desplazada. No se identifican otras lesiones traumáticas en esqueleto torácico. Sonda enteral con extremo distal en estómago.
Impresión diagnóstica: Extenso neumotórax, neumomediastino, enfisema intersticial y subcutáneo, de causa no evidente Focos de condensación-atelectasia bibasales y nódulos centrolobulillares bilaterales, de aspecto inflamatorio- infeccioso. Considerar aspiración. Fractura del cuerpo del esternón, no desplazada.